Descripción de hallazgos: Árbol tráqueo-bronquial principal permeable. No se observa focos de condensación, ni nódulos de aspecto sospechoso. Pequeño nódulo de 4 mm en el segmento basal lateral izquierdo. Sin cambios respecto a examen previo. Leve enfisema pulmonar. Vasos mediastínicos sin alteraciones, de calibre normal. No se observa linfonodos mediastínicos aumentados de tamaño. Corazón de tamaño normal. No se observa lesiones en esqueleto óseo.
Impresión: Examen sin evidencias de diseminación torácica. Leve enfisema. Nódulo pulmonar de comportamiento benigno, estable.